Hallazgos:
Árbol tráqueo-bronquial principal permeable. Grandes vasos mediastínicos de trayecto y calibre normal. Opacidades pulmonares apicales bilaterales de aspecto cicatricial. Pequeño nódulo pulmonar de 3 mm en el segmento superior del LID, sin cambios. Superficies pleurales y pericardio sin alteraciones. No se observa linfonodos mediastínicos aumentados de tamaño. Corazón de tamaño normal. Bocio difuso multinodular. Algunos nodulos han aumentado de tamaño a expensas de su componente quístico. No se observan lesiones del esqueleto torácico.

Impresión:
Opacidades pulmonares apicales bilaterales de aspecto cicatricial. Nódulo pulmonar derecho de aspecto benigno (estable en tamaño por mas de 2 años). Bocio difuso multinodular.